TC de tórax

Hallazgos:
Examen técnicamente adecuado, con buena opacificación de la arteria pulmonar y sus ramas. Se observa defectos de llene en bifurcación de ramas principales derechas que se continuan hacia distal por ramas segmentarias a todos los lóbulos. Defecto de llene en bifurcación a lingula y lóbulo inferior. Tronco de la arteria pulmonar de 22 mm de diámetro. Cámaras cardiacas de tamaño conservado, con relación VD/VI < 1. Leve derrame pericárdico. Se observa reflujo del medio de contraste a hígado Grandes vasos mediastínicos sin alteraciones. No se observan linfonodos mediastínicos aumentados de tamaño. Derrame pleural bilateral, leve a derecha y moderado a izquierda. Atelectasia lóbulo inferior izquierdo. Bandas atelectásicas subsegmentarias bibasales. Ascenso diafragmático derecho con atelectasia pasiva inferior. Árbol traqueo-bronquial principal permeable. No se observan nódulos sospechosos Esqueleto torácico sin lesiones traumáticas ni infiltrativas evidentes.

Impresión:
Tromboembolismo pulmonar bilateral sin signos de sobrecarga cardiaca derecha. Derrame pleural bilateral mayor a izquierda Atelectasias basales bilaterales.